Informe de TC de tórax

Descripción de hallazgos:
Vía aérea principal permeable. No se observa focos de condensación. Banda parenquimatosa cicatricial basal izquierda. Pequeño nódulo sólido del segmento basal posterior del lóbulo inferior izquierdo, de 4 mm, que no presenta cambios respecto a cortes de tórax de tomografía de abdomen de marzo de 2017. Otros dos pequeños nódulos de 3 mm en el segmento medial del lóbulo medio (imagen 191 y 202), el que es comparable también está sin cambios. No se observa derrame pleural. Grandes vasos mediastínicos de calibre normal, permeables. Corazón de tamaño normal, no se observa derrame pericárdico. No se observa adenopatías. No se identifica lesiones óseas destructivas. Anastomosis esófago enteral.

Impresión:
Pequeños nódulos pulmonares, de naturaleza indeterminada, estables en tamaño.